Informe de TC de tórax
Descripción de hallazgos: Vía aérea principal permeable. No se observa focos de condensación ni nódulos pulmonares sospechosos. No se identifica derrame pleural. Grandes vasos del mediastino permeables y de calibre normal. Corazón de tamaño normal, sin derrame pericárdico. Calcificaciones en arterias coronarias. Linfonodos mediastínicos de tamaño normal. No se observa adenopatías hiliares ni axilares. Esqueleto torácico sin lesiones destructivas.
Impresión diagnóstica: Ateromatosis coronaria.